Hallazgos:
Examen limitado por hipoinsuflación y artefacto de movimiento respiratorio. Árbol traqueo-bronquial principal permeable. Ha aparecido mayor compromiso pulmonar con opacidades en vidrio esmerilado, además de la progresión de las opacidades centrolobulillares descritas previamente, las que ahora ocupan ambos campos pulmonares, algunas adoptando morfología en “árbol en brote”. Leve engrosamiento del intersticio interlobulillar. Atelectasia parcial de segmentos basales posteriores derechos. Superficies pleurales y pericardio sin alteraciones. Ha aparecido leve derrame pleural bilateral mayor a derecha. Corazón de tamaño aumentado. Grandes vasos mediastínicos de trayecto y calibre normales. Se han hecho evidentes algunas adenopatías paratraqueal inferior derecha y subcarinal de hasta 10 mm. Esqueleto torácico sin lesiones traumáticas ni infiltrativas evidentes. Catéter venoso yugular derecho con catéter cuyo extremo distal se ubica en vena cava superior, sin cambios.

Impresión:
Progresión de las opacidades centrolobulillares descritas en examen previo, con aparición de vidrio esmerilado difuso y adenopatías mediastínicas, en contexto de cuadro inflamatorio- infeccioso en evolución. Aumento del tamaño cardiaco y signos de congestión pulmonar. Aparición de leve derrame pleural bilateral mayor a derecha. Atelectasia de segmentos basales posteriores derechos, de mayor magnitud.